Informe de TC de tórax
Hallazgos: Tráquea y bronquios permeables. Pulmones sin imágenes de condensación. Persiste sin cambios la pequeña opacidad nodular en vidrio esmerilado de 7 mm del lóbulo inferior derecho (imagen 222). Superficies pleurales y pericardio sin alteraciones. Corazón de tamaño normal. Grandes vasos mediastínicos de trayecto y calibre normales. No se observan linfonodos mediastínicos aumentados de tamaño. Esqueleto torácico sin lesiones traumáticas ni infiltrativas. Nódulo cutáneo dorsal derecho sin cambios en los controles.
Impresión: Examen sin cambios al comparar con estudio previo.